Descripción de hallazgos:
Vía aérea principal permeable. No se observa imágenes de condensación ni nódulos pulmonares mayores de 3 mm. Superficies pleurales y pericardio sin alteraciones. Corazón de tamaño normal. Grandes vasos mediastínicos de trayecto y calibre normales. No se observan linfonodos mediastínicos aumentados de tamaño. Esqueleto torácico sin lesiones infiltrativas. Pequeña hernia hiatal por deslizamiento.

Impresión diagnóstica:
Examen sin evidencia de diseminación torácica de primario conocido.